INFORME DE TC DE TÓRAX
HALLAZGOS: Lesión focal hepática, neumonía Covid, sospecha de tromboembolismo pulmonar. Hallazgos. Contraste límite de la arteria pulmonar y sus ramas, no se identificaron en estas condiciones defectos de llenado compatibles con trombos. Tronco de la arteria pulmonar de calibre conservado, mide 24 mm. Corazón con leve dilatación de la aurícula izquierda. No se observa derrame pericárdico. Aorta torácica permeable y de calibre normal. Pequeña hernia hiatal por deslizamiento. No se observa derrame pleural ni adenopatías mediastínicas. Linfonodos hiliares derechos de hasta 11 mm. Vía aérea principal permeable. El compromiso pulmonar bilateral persiste similar en extensión respecto a tomografía del 12 de junio, han aparecido algunos focos de condensación periféricos en zonas donde previamente se observaba vidrio esmerilado en el lóbulo superior derecho y lóbulos inferiores y el vidrio esmerilado se acompaña de mayor engrosamiento septal. No se observan lesiones óseas de carácter agresivo.
IMPRESIÓN: Sin evidencias de tromboembolismo pulmonar. Estabilidad del compromiso pulmonar bilateral. Pequeñas adenopatías hiliares derechas. Hernia hiatal.